Descripción de hallazgos:
Árbol traqueo-bronquial principal permeable. Nódulo sólido (imagen 355) de 6 mm en segmento basal posterior de LII. Pequeño nódulo de 3 mm en el segmento apical del lóbulo superior derecho (imagen 138). Nódulos calcificados bilaterales, benignos. No se observa imágenes de condensación. Corazón de tamaño normal. Superficies pleurales y pericardio sin alteraciones. Grandes vasos mediastínicos de trayecto y calibre normales. Adenopatías en región cervical inferolateral y supraclavicular a izquierda, de 13 mm. No se observa linfonodos mediastínicos aumentados de tamaño. Esqueleto torácico sin lesiones. Incurvación escoliótica en columna dorsolumbar de convexidad izquierda. Imagen nodular de 10 mm parcialmente delimitada en la región mamaria derecha, inespecífica.

Impresión diagnóstica:
Adenopatías cervicales inferiores y supraclaviculares a izquierda. Nódulos pulmonar bilaterales, inespecíficos.